Tomografía computada de tórax

Hallazgos:
Árbol tráqueo-bronquial principal permeable. Grandes vasos mediastínicos de trayecto y calibre normal. Pulmones bien insuflados, sin imágenes de condensación. Persiste un tenue patron de atenuación en mosaico, con de zonas de menor atenuación con vasos de menor calibre y la discreta dilatación cilíndrica y aumento de grosor de las paredes de bronquios subsegmentarios, especialmente en los lóbulos inferiores. También persisten nódulos calcificados de 3 mm, uno en el segmento anteromedial del lobulo inferior izquierdo, y otro en el segmento basal lateral del lóbulo inferior derecho, que no han aumentado de tamaño respecto a control previo. No se observa derrame pleural. No se observa linfonodos mediastínicos aumentados de tamaño. Corazón de tamaño normal.

Impresión diagnóstica:
Hallazgos compatibles con enfermedad de la vía aérea periférica (bronquiolitis constrictiva), probablemente como manifestación de su enfermedad de base, sin cambios significativos respecto a exámenes previos. Nódulos calcificados bilaterales, benignos, sin cambios.